Hallazgos:
Árbol traqueo-bronquial principal permeable. Aparición de opacidad nodular triangular de 13 x 27 peribronquial del segmento basal lateral del LII (imagen 226). Leve aumento de tamaño de algunos nódulos pulmonares sólidos bilaterales, previamente descritos. Aumentando también de tamaño las cavitaciones. A modo de ejemplo, un nódulo lingular mide 5 mm (imagen 138) y previamente 4 mm. Superficies pleurales y pericardio sin alteraciones. Corazón de tamaño normal. Grandes vasos mediastínicos de trayecto y calibre conservado. Reservorio de quimioterapia en región pectoral derecha, con extremo distal del catéter en vena cava superior. No se identifica linfonodos mediastínicos aumentados de tamaño. Esqueleto torácico sin lesiones infiltrativas evidentes.

Impresión:
Control de cáncer de colon con aumento de tamaño de los nódulos pulmonares y aparición de opacidad nodular basal izquierda.